TC de tórax

Descripción de hallazgos:
Árbol traqueo-bronquial principal permeable. No se observa focos de condensación ni nódulos pulmonares de carácter sospechoso. Bandas parenquimatosas de aspecto cicatricial en el lóbulo inferior izquierdo y en el lóbulo medio. Nódulo subpleural en el segmento anterior del lóbulo superior derecho de 3 mm, sin cambios. En la base derecha se identifica una placa pleural de 26 mm, con calcificaciones centrales, otra placa calcificada de 4 mm, sin variaciones significativas con respecto al estudio previo. No se observa derrame pleural. Superficie pericárdica sin alteraciones. Corazón de tamaño normal. Grandes vasos mediastínicos de calibre y trayecto normales. No se observa linfonodos mediastínicos aumentados de tamaño. Esqueleto torácico sin lesiones traumáticas ni infiltrativas evidentes.

Impresión diagnóstica:
Placas pleurales calcificadas derechas, sin variaciones significativas.